INFORME DE TC DE TÓRAX

HALLAZGOS:
Examen con artefactos de movimiento. Árbol traqueo-bronquial principal permeable. No se observan signos evidente engrosamiento intersticial. Han aparecido focos de condensación en forma bilateral con compromiso multilobar, predominantemente hacia los lóbulos superiores y lóbulo medio, con relativo respecto de la periferia pulmonar, particularmente en el pulmón derecho. Estas condensaciones también comprometen al lóbulo medio y de similares características. El compromiso es asimétrico, mayor en el lado derecho. Moderado derrame pleural bilateral, el que ha aumentado en comparación con examen previo. Atelectasia en los lóbulos inferiores en relación al derrame. En el lado derecho se observa un leve aumento atenuación en vidrio esmerilado adyacente a la atelectasia. Pericardio sin alteraciones. Corazón con tamaño dentro de límites normales. Grandes vasos mediastínicos de trayecto y calibre conservado. Banda No se observan linfonodos mediastínicos aumentados de tamaño. Esqueleto torácico sin lesiones infiltrativas. Sonda enteral con extremo distal en la cámara gástrica. Leve dilatación esofágica. Catéter venoso central yugular derecho con extremo distal en vena cava superior.

IMPRESIÓN:
Focos de condensación bilaterales que pueden corresponder a un compromiso infeccioso. Plantean el diagnóstico diferencial con edema alveolar debido a los antecedentes y la distribución de las lesiones, pero no hay evidencias de edema peribronquial o septal en este examen que apoyen este diagnóstico. Moderado derrame pleural bilateral, de mayor cuantía tiene examen previo. Cardiomegalia. Mínimo neumoperitoneo.